Tomografía computada de tórax
Hallazgos: Tráquea y bronquios principales permeables y de calibre normal. Nódulos pulmonares sólidos derechos de distribución aleatoria y bordes bien definidos, los de mayor tamaño en el segmento medial del lóbulo medio de 6 mm (imagen 139) y en segmento anterior del lóbulo superior derecho de 6 mm (imagen 111), no presentes en estudio previo. En el lado izquierdo persiste un nódulo de 3 mm sin cambios. Opacidades en vidrio esmerilado en segmentos basales posteriores y laterales de ambos lóbulos inferiores asociado a retículo y algunas opacidades lineales en la base izquierda residuales que no estaba presente en estudio anterior Leve reticulado subpleural en el lóbulo superior izquierdo post-actínico. No se observa derrame pleural. No se observan linfonodos mediastínicos mayores de 10 mm. Ganglio axilar izquierdo de leve mayor tamaño que en estudio previo, mide 8 mm. Corazón de tamaño normal. Placas parietales calcificadas en aorta y vasos supraaórticos. Clips quirúrgicos en la mama izquierda. Cambios degenerativos de columna vertebral. Nódulo tiroideo de menor tamaño respecto a estudio previo.
Impresión diagnóstica: Nódulos pulmonares derechos de aspecto metastásico. Signos de enfermedad pulmonar intersticial con patrón no específico. Ateromatosis aórtica.